Informe de TC de tórax

Hallazgos:
Cánula traqueal bien situada. Secreciones bronquiales. Se han resuelto las opacidades de relleno alveolar en los lóbulos inferiores al comparar con estudio previo, actualmente se observan bandas parenquimatosas atelectásicas. Persisten escasos en el nódulos centrolobulillares. Han aparecido focos de relleno alveolar en el segmento posterior del lóbulo superior derecho, de ubicación peribronquial. Enfisema pulmonar sin cambios. No se observan nódulos mayores de 5 mm. Pleura normal. Aorta de trayecto y calibre conservado. Arteria pulmonar de calibre normal, mide 27 mm. Corazón de tamaño normal. Linfonodos mediastínicos e hiliares aumentados de tamaño, menor que en estudio previo. Sonda enteral avanzada abdomen. Esófago de grosor conservado. Estructura ósea sin lesiones destructivas o infiltrativas.

Impresión diagnóstica:
Resolución de los focos de condensación en los lóbulos inferiores. Aparición de focos de relleno alveolar en el segmento posterior del lóbulo superior derecho. Leve menor tamaño de adenopatías mediastínicas e hiliares.